Informe de TC de tórax

Hallazgos:
El nódulo pulmonar que se observaba en exámenes previos en el segmento anterior del lóbulo superior ya no se observa. Ha aumentado levemente la opacidad de condensación del segmento medial del lóbulo medio que se asocia a dilatación bronquial. Han aparecido opacidades en vidrio esmerilado de distribución peribronquial en los segmentos basales del lóbulo inferior derecho, que se asocian a secreciones en el árbol bronquial y leve engrosamiento de las paredes y una gruesa banda lineal de aspecto atelectásico. También se observan tenues focos en vidrio esmerilado adyacente al segmento lingular inferior e impactación mucosa de la vía aérea y secreciones en el lumen del bronquio para el segmento posterior del lóbulo inferior izquierdo. No se observa derrame pleural. Leves imágenes de enfisema pulmonar. Superficies pleurales normales. Grandes vasos de configuración y calibre conservado. Ateromatosis aórtica. Corazón de tamaño normal. No se observan linfonodos hiliares o mediastínicos aumentados de tamaño. Glándulas suprarrenales normales. Quiste renal izquierdo y quistes hepáticos.

Impresión:
Regresión del nódulo pulmonar visualizado en el lóbulo superior derecho en estudios previos. Condensación en el lóbulo medio y opacidades de aspecto inflamatorio - infeccioso en segmentos basales del lóbulo inferior derecho y segmento lingular inferior. Ateromatosis aórtica.